Descripción de hallazgos: Árbol tráqueo-bronquial principal permeable. Grandes vasos mediastínicos de trayecto y calibre normal. Ascenso del hemidiafragma derecho. Pulmones bien insuflados, condensación basal atelectásica derecha No se observa derrame pleural. No se observa linfonodos mediastínicos aumentados de tamaño. Corazón de tamaño normal.
Impresión: Ascenso del hemidiafragma derecho.